Hallazgos: Vía aérea principal permeable. Cánula de traqueostomía, bien posicionada. No se observa neumotórax ni focos de condensación. Moderado derrame pleural derecho, de similar cuantía y sin signos de loculación. Prácticamente se ha resuelto el derrame pleural izquierdo. Atelectasias subsegmentarias en lóbulo inferior derecho y bandas basales izquierdas. Dos catéteres centrales izquierdos, uno yugular y otro subclavio con extremos distales en vena cava superior. Trombo parcial, ubicado cefálico a la inserción del catéter venoso yugular izquierdo de doble lumen. También persisten las pequeñas imágenes hipodensas en el lumen de vena braquiocefálica derecha y de vena cava superior en relación al trayecto de los catéteres, sugerentes de trombos no obstructivos. Se ha instalado una vía venosa subclavia derecha, con extremo distal en vena cava superior. Placas ateromatosas mixtas de la aorta y troncos supraaórticos, con placa de aspecto vulnerable en arteria subclavia izquierda, sin cambios significativos. No se observa colecciones mediastínicas ni tampoco en relación a la esternotomía. No se aprecia derrame pericárdico. No identifico adenopatías en mediastino. Sonda enteral avanzada a abdomen.
Impresión: Moderado derrame pleural derecho, de similar cuantía y sin signos de loculación. Se ha resuelto el derrame pleural izquierdo. Trombosis parcial de la vena yugular izquierda cefálico a la inserción del catéter. Resto del estudio sin cambios significativos.